Descripción de hallazgos: Vía aérea central permeable. Placas pleurales bilaterales pequeñas. En la base del hemitórax derecho se observa una gruesa placa pleural calcificada, en relación a la cual se aprecia un foco de ocupación el espacio aéreo de morfología nodular con disminución de volumen e incurvación de las estructuras broncovasculares, con aspecto de una atelectasia redonda. Adyacente a esta se observa otra imagen nodular de 33 mm con una gruesa calcificación en su espesor, de contornos bien delimitados. Tenues opacidades reticulares y densidades nodulares periféricas pulmonares bilaterales, mayores en los lóbulos superiores. No se observa derrame pleural ni neumotórax. Grandes vasos mediastínicos de trayecto y calibre normales, con algunas placas de ateromas parietales aórticas. Corazón de tamaño normal. Calcificaciones en arterias coronarias. Linfonodos mediastínicos paratraqueales bilaterales, subaórticos, subcarinales, periesofágicos e hiliares aumentados de tamaño hasta aproximadamente 15 mm en el hilio izquierdo, estos últimos con algunas calcificaciones puntiformes. Pequeña hernia hiatal por deslizamiento.
Impresión: Enfermedad pleuro-pulmonar caracterizada por placa pleural diafragmática calcificada y atelectasia redonda, posiblemente relacionada a exposición a asbesto, si bien llama la atención el compromiso unilateral. Nódulo basal derecho que puede estar en el mismo contexto o corresponder a una lesión pleural independiente Adenopatías mediastínicas e hiliares bilaterales. Ateromatosis cálcica aórtica y de arterias coronarias. Pequeña hernia hiatal por deslizamiento.